Hallazgos:
Examen técnicamente adecuado, con buena opacificación de la arteria pulmonar y sus ramas. No se observan defectos de llene en el árbol arterial pulmonar compatibles con trombos. Tronco de la arteria pulmonar de 28 mm de diámetro. Cámaras cardiacas de tamaño conservado, con relación VD/VI < 1. Grandes vasos mediastínicos sin alteraciones. No se observan linfonodos mediastínicos aumentados de tamaño. Superficies pleurales y pericardio sin alteraciones. Árbol traqueo-bronquial principal permeable. Pulmones adecuadamente insuflados, sin imágenes de condensación ni nódulos. Esqueleto torácico sin lesiones traumáticas ni infiltrativas evidentes. Adenopatías en cadenas mamarias internas, epipericárdicas y axilares bilaterales (hasta 12 mm) sin cambios significativos respecto estudio previo. Esqueleto torácico sin lesiones infiltrativas ni destructivas. Bazo aumentado de tamaño, mide hasta 16 cm en su eje longitudinal.

Impresión diagnóstica:
Examen sin evidencia de tromboembolismo pulmonar. Adenopatías en cadenas mamarias y regiones axilares asociadas a esplenomegalia, inespecíficas, sin cambios significativos resto respecto estudio previo. Podrían estar en contexto de síndrome linfoproliferativo.